Hallazgos:
Árbol tráqueo-bronquial principal permeable. Grandes vasos mediastínicos de trayecto y calibre normal. Pulmones bien insuflados. Focos de condensación y zonas de atenuación en vidrio esmerilado bilaterales de predominio en lobulo superior derecho, asociada formaciones quísticas en ambos pulmones, presentes en su mayoría en los lóbulos superiores. En algunas zonas se observa bronquiolectasias por tracción que sugieren desarrollo de fibrosis. No se observa derrame pleural. Se observa algunos linfonodos mediastínicos de tamaño dentro de límites normales. Corazón de tamaño normal.

Impresión:
Imágenes compatibles con neumonia por Pneumocystis Jirovecci.